Informe de TC de tórax
Antecedentes clínicos: Sarcoma alveolar muslo izquierdo. No se cuenta con tomografías previas.
Hallazgos: Vía aérea principal permeable. No se observa focos de condensación. Varios nódulos pulmonares sólidos bilaterales de distribución aleatoria, que varían entre de 2 y 15 mm, este último ubicado en el segmento basal medial del lóbulo inferior derecho (imagen 167). Pequeños nódulos en vidrio esmerilado de 5 mm en el segmento anterior del lóbulo superior derecho. No se observa derrame pleural ni pericárdico. Grandes vasos mediastínicos permeables y de calibre conservado. Corazón de tamaño normal. Linfonodos mediastínicos de tamaño normal. No se observa adenopatías axilares. Esqueleto torácico sin lesiones infiltrativas.
Impresión: Nódulos pulmonares bilaterales compatibles con implantes secundarios.